TC de tórax
Descripción de hallazgos: Tráquea y vía aérea central permeables. No observo nódulos pulmonares sospechosos. Bandas atelectásicas en ambos lóbulos inferiores y en lóbulo medio, elevación del hemi diafragma derecho. No observo derrame pleural ni pericárdico. Este estudio no contrastado no demostró adenopatías mediastínicas.
Impresión: Atelectasias bi basales. No observo evidencia de diseminación torácica de primario conocido.